TC de tórax

Hallazgos:
Examen limitado por artefacto de movimiento respiratorio. En estas condiciones no se observa defecto de llene sugerente de trombos en arteria pulmonar ni ramas principales. La evaluación de ramas segmentarias, sobretodo en segmentos inferiores es limitada. La arteria pulmonar mide 2,9cm en su tronco principal. Corazón de tamaño normal. No se observa derrame pericardico. Aorta de calibre normal, con placas ateromatosas cálcicas a nivel del cayado. Árbol tráqueo-bronquial principal permeable. Foco de condensación subsegmentario bibasal posterior, mayor a izquierda. Pequeña área de opacidad en vidrio esmerilado en el segmento apical del lóbulo superior derecho. No se observa derrame pleural. Grandes vasos mediastínicos de trayecto y calibre normal. No se observa linfonodos mediastínicos aumentados de tamaño. Nódulo tiroideo derecho de 18mm. En cortes abdominales se observa lesión de aspecto neoplásico en la cola del páncreas de 7,8cm de diámetro.

Impresión:
Examen negativo para trombo embolismo pulmonar en las condiciones descritas. Focos de condensación subsegmentarios bibasales bilaterales, mayor a izquierda. Masa en cola de páncreas de neoplásico. Pudiera corresponder a un tumor microquistico seroso. De estimarse clínicamente necesario pudiera ser de utilidad RM de páncreas para una mejor caracterización.